Informe de TC de tórax
Descripción de hallazgos: Vía aérea principal permeable. No se observa focos de condensación. Ha desaparecido la opacidad en vidrio esmerilado del segmento basal posterior del lóbulo inferior izquierdo. Pequeño nódulo de 2 mm en la periferia del segmento anterior de lóbulo superior derecho, sin cambios (imagen 73). Pequeños nódulos poligonales subpleurales en el lóbulo superior derecho, compatibles con linfonodos intrapulmonares. Opacidad nodular adyacente a la cisura menor en el segmento basal anterior del lóbulo inferior derecho, de 8 mm, sin cambios significativos. Opacidad parenquimatosa en banda en la región medial del lóbulo superior izquierdo, asociada a leve retracción pleural y algunas bronquiolectasias por tracción, sin variaciones, posiblemente corresponda a cambios post actínicos. No se observa derrame ni engrosamientos pleurales. Corazón de tamaño normal. Grandes vasos del mediastino de calibre normal. No se observan adenopatías del mediastino. Linfonodos hiliares izquierdos calcificados. Espondilosis y discopatías degenerativas multisegmentarias. No se identifica lesiones óseas destructivas.
Impresión: Regresión total de la opacidad en vidrio esmerilado del LII. Resto del examen sin cambios significativos.